TOMOGRAFÍA COMPUTADA DE TÓRAX
ANTECEDENTES: Control de neumonía. Se compara con tomografía del 13 de marzo de 2017.
DESCRIPCIÓN DE HALLAZGOS: Tubo traqueal bien situado. Tráquea y bronquios permeables. Atelectasia en los lóbulos superiores, sin variaciones. Se ha resuelto el derrame pleural bilateral y atelectasia - condensación en lóbulos inferiores. También se han resuelto las opacidades en vidrio esmerilado que se observaban en el lóbulo medio y lóbulo inferior derecho. No han aparecido otros focos de condensación. Vía venosa en vena cava superior. Aorta torácica y arteria pulmonar sin cambios. Corazón de tamaño normal. No se observan adenopatías hiliares o mediastínicas. Sonda enteral avanzada abdomen.